TC de tórax
Hallazgos: Adecuada opacificación del tronco de la arteria pulmonar y sus ramas.No se observan defectos de llenado sugerentes de trombos.El tronco de la arteria pulmonar alcanza 26 mm de diámetro. El calibre de las arterias bronquiales se encuentra dentro del rango normal. Atelectasias subsegmentarias basal posterior y lateral bilaterales. La relación entre el diámetro del ventrículo derecho y el ventrículo izquierdo es menor a 1. No se observan adenopatías mediastínicas, derrame pericárdico ni derrame pleural. Incidentalmente se observa marcada hepatomegalia a asociada a disminución de la densidad hepática en forma difusa. Clips metálicos de colecistectomía y suturas metálicas gástricas.
Impresión: Examen negativo para TEP. Atelectasias subsegmentarias basal posterior y lateral bilaterales. Esteatosis hepática y hepatomegalia.